Informe de TC de tórax

Hallazgos:
Árbol traqueo-bronquial permeable. Enfisema centrolobulillar, panlobulillar y paraseptal severo con mayor compromiso del lóbulo inferior izquierdo. Condensación, vidrio esmerilado y atelectasia en el segmento anterior del lóbulo superior izquierdo y segmento en língular inferior. Bandas parenquimatosas lineales residuales en la base hemitórax derecho. No se observa nódulos sospechosos. Superficies pleurales y pericardio sin alteraciones. Corazón de tamaño normal. La relación VD - VI es menor de 1. Calcificaciones en la pared aortica y territorio coronario izquierdo. Grandes vasos mediastínicos de trayecto y calibre normales. En el territorio vascular pulmonar no se observan defectos de llene que sugieran trombos. El tronco de la arteria pulmonar de calibre conservado, mide 26 mm. Se observan linfonodos mediastínicos subaórtica y paratraqueal inferior izquierda de 10 mm. Esqueleto torácico sin lesiones infiltrativas. Fractura por aplastamiento del cuerpo vertebral de T12 con cambios degenerativos discales adyacentes Fracturas costales antiguas. Pequeña hernia hiatal por deslizamiento. Quistes hepáticos.

Impresión:
Examen sin hallazgos sugerentes de tromboembolismo pulmonar Enfisema pulmonar severo. Condensación y atelectasia en el lóbulo superior izquierdo. Aterosclerosis aórtica y coronaria.